INFORME DE TC DE TÓRAX

HALLAZGOS:
Vía aérea principal permeable. No se observa focos de condensación ni nódulos pulmonares de morfología sospechosa, tampoco signos de enfermedad intersticial. Superficie pleural lisa, sin derrame. Grandes vasos mediastínicos de calibre normal. Corazón de tamaño normal, no se observa derrame pericárdico, tampoco se identificaron adenopatías. Presencia de tejido tímico en mediastino anterior, posiblemente por hiperplasia, sin nódulos. Pequeñas hernias diafragmáticas posteriores con contenido adiposo, sin signos de complicación. Sin lesiones óseas de carácter agresivo.

IMPRESIÓN:
Sin hallazgos de significado patológico.